TOMOGRAFÍA COMPUTADA DE TÓRAX
HALLAZGOS: Examen técnicamente adecuado, con buena opacificación de la arteria pulmonar y sus ramas. Se observan defectos de llene endovasculares compatibles con trombos a nivel de la arteria pulmonar derecha principal, rama segmentaria para el segmento lateral de la língula, rama para el lóbulo inferior derecho y sus ramas. Tronco de la arteria pulmonar de 23 mm de diámetro. Relación VD/VI < 1. Grandes vasos mediastínicos sin alteraciones. No se observan linfonodos mediastínicos aumentados de tamaño. Corazón de tamaño normal. Superficies pleurales y pericardio sin alteraciones. Árbol traqueo-bronquial principal permeable. Pulmones adecuadamente insuflados, sin imágenes de condensación ni nódulos sospechosos. Cambios degenerativos de la columna dorsal. Colelitiasis.
IMPRESIÓN: Tromboembolismo pulmonar derecho según lo descrito, sin hallazgos imagenológicos sugerentes de sobrecarga de ventrículo derecho.